Hallazgos: Tráquea y bronquios permeables, de calibre conservado. Parénquima pulmonar de estructura normal, sin focos de condensación ni nódulos mayor de 3 mm. Bandas lineales de aspecto atelectásico basal izquierdo. No se observa derrame pleural. Grandes vasos de trayecto y calibre conservados. Cambios post cirugía de revascularización miocárdica. Corazón levemente aumentado de tamaño. Pericardio sin alteraciones. Linfonodos hiliares y mediastínicos de tamaño normal. Suturas metálicas esternales.
Impresión diagnóstica: Examen sin hallazgos sugerentes de diseminacion secundaria en el tórax. Arteriosclerosis aórtica y coronaria.